TC de tórax

Hallazgos:
Tráquea y bronquios principales permeables. Respecto a examen previo persiste compromiso pulmonar difuso caracterizado por áreas de relleno alveolar, opacidades reticulares de ambos campos pulmonares, que no ha variado significativamente. Atelectasia pasiva segmentos basales de ambos lóbulos inferiores. Derrame pleural bilateral de leve cuantía, sin variación respecto a estudio previo. Aorta torácica de calibre normal, con calcificación parietal. Arteria pulmonar de calibre normal. Abundante calcificación coronaria, cerclaje de alambre y clips de cirugía de revascularización miocárdica. Adenopatía axilar baja izquierda de 15 mm, que ha aumentado respecto a control previo. Adenopatías mediastínicas, la mayor de tamaño paratraqueal inferior derecha, mide 11 mm y es de mayor tamaño que en estudio previo. No hay derrame pericárdico. Vía venosa central yugular interna izquierda con extremo distal de catéter en vena cava superior.

Impresión diagnóstica:
Compromiso pulmonar difuso, de patrón mixto intersticial y alveolar, sin variación respecto a control previo. Derrame pleural bilateral estable. Aumento de tamaño de adenopatía axilar izquierda y adenopatías mediastínicas.